Tomografía computada de tórax
Hallazgos: Tráquea y árbol bronquial principal permeables. No se observa focos de condensación. Han aparecido múltiples nódulos sólidos (al menos 40) de distribución aleatoria localizados en todos los lóbulos pulmonares. Los de mayor tamaño se ubican en el segmento apical de LSD de 7 mm localizado (imagen 149), y dos en segmento medial del LM de 6 y 5 mm respectivamente (imagen 267), los restantes son de menor tamaño. Corazón de tamaño normal. Pericardio sin lesiones. Grandes vasos mediastínicos de trayecto conservado. El tronco de la arteria pulmonar mide 29 mm. Se ha retirado el catéter venoso derecho y se ha instalado un catéter venoso de inserción periférica izquierdo con extremo distal en vena cava superior. No se observa linfonodos mediastínicos, hiliares ni axilares mayores de 10 mm. No se observa lesiones óseas de aspecto agresivo. Diminución de la densidad hepática en forma difusa. Leve cuantía de tejido fibroglandular mamario retromamilar bilateral, de menor tamaño y menos nodular que en estudio previo.
Impresión: Sin evidencia de neumonía. Aparición de pequeños y múltiples nódulos pulmonares bilaterales, con aspecto de implantes secundarios. Esteatosis hepática difusa.